Tomografía computada de tórax
Descripción de hallazgos: Examen técnicamente adecuado, con buena opacificación de la arteria pulmonar y sus ramas. No se observan defectos de llene en el árbol arterial pulmonar compatibles con trombos. Tronco de la arteria pulmonar de 33 mm de diámetro. Relación VD/VI < 1. Grandes vasos mediastínicos sin alteraciones. Corazón de tamaño normal. No se observa derrame pericárdico. No se observan linfonodos mediastínicos aumentados de tamaño. Moderado derrame pleural derecho. Árbol traqueo-bronquial principal permeable. Atelectasia del LID. Atelectasias subsegmentarias en LSD y LII. No se observan imágenes de condensación. Colección subfrénica posterior derecha y nuemoperitoneo Esqueleto torácico sin lesiones. Neumoperitoneo
Impresión: Examen sin evidencias de tromboembolismo pulmonar. Dilatación del tronco de la arteria pulmonar. Moderado derrame pleural derecho. Atelectasia del LID. Colección hidroaérea subfrénica derecha y neumoperitoneo